TC de tórax

Hallazgos:
Árbol traqueobronquial principal permeable. Pulmones sin focos de condensación ni nódulos sospechosos. Pequeña banda atelectásica basal izquierda y del aspecto inferior lingular. No se aprecia derrame pleural ni neumotórax. Corazón de tamaño normal. Pericardio sin alteraciones. Grandes vasos mediastínicos de calibre normales. Origen bovino de la arteria carótida izquierda previamente descrito. No se observan linfonodos mediastínicos aumentados de tamaño. Sin lesiones óseas traumáticas ni destructivas evidentes. Incidentalmente se visualiza una lesión calcificada intrarraquídea, intradural, aparentemente extramedular a nivel T9 - T10, que probablemente corresponde a un meningioma calcificado, sin cambios. El resto del estudio no presenta cambios de relevancia que consignar.

Impresión diagnóstica:
Control de cáncer de mama sin evidencias de diseminación torácica. Posible meningioma calcificado, se siguiere caracterizar con resonancia magnética. Ateromatosis aórtica.